DESCRIPCIÓN DE HALLAZGOS: Vía aérea central permeable. No se observa imagen de condensación. Nódulo pulmonar de 5 mm en el segmento ápico-posterior del lóbulo superior izquierdo, sin variaciones. No se observa derrame pleural ni neumotórax. Grandes vasos mediastínicos de calibre normal, con algunas placas de ateroma parietales aórticas y en troncos supraaórticos. Corazón de tamaño normal. Linfonodos mediastínicos sin cambios. Nódulo tiroideo heterogéneo de 21 mm en la unión del istmo y del lóbulo izquierdo. Aumento difuso de la densidad del esqueleto torácico sin cambios.
IMPRESIÓN DIAGNÓSTICA: Nódulo pulmonar izquierdo de naturaleza indeterminada, estable en tamaño. Nódulo tiroideo. Aumento difuso de la densidad del esqueleto torácico, posiblemente en contexto de enfermedad de base. Ateromatosis cálcica aórtica y de troncos supraaórticos. INFORME PACIENTE PROTOCOLO SEGÚN RECIST LESIONES TARGET No. LESIONES NO TARGET Nº Órgano Subsitio 1 Esqueleto Vértebras, costillas, esternón, escápulas, clavículas Presente LESIONES NUEVAS No.